INFORME DE TC DE TÓRAX

DESCRIPCIÓN DE HALLAZGOS:
Extensa condensación que compromete ambos lóbulos inferiores. Existe una masa pulmonar en el lóbulo superior derecho, de 10 cm aproximadamente, que se asocia a otras mas pequeñas en el lóbulo superior izquierdo, asociadas a imágenes de árbol en brote, engrosamiento de septos axiales y periféricos, bronquioloectasias y pequeños nódulos centrolobulillares de distribución al asar. Tubo endotraqueal correctamente posicionado. Adenopatias paratraqueales de hasta 11 mm. No se identifica neumotórax Aorta toráxica con calcificaciones en arco aortico y tronco de arteria pulmonar de calibre normal.

IMPRESIÓN:
Masas pulmonares de aspecto neoplásico, con signos de diseminación linfática. Condensación de ambos lóbulos inferiores.